Informe de TC de tórax
Antecedentes clínicos: Obs enfermedad pulmonar difusa. Tabaquismo. Obs neoplasia pulmonar.
Descripción de hallazgos: Tráquea y bronquios permeables. Secreciones en la tráquea y bronquios derechos. Bandas atelectásicas subsegmentarias en la base derecha. Leve enfisema pulmonar y escasas opacidades reticulares. No se observan focos de condensación o nódulos mayores de 3 mm. No se observa derrame pleural. Aorta torácica de trayecto y calibre conservado. Placas de ateroma en la pared aórtica y arterias coronarias. Arteria pulmonar de calibre normal. Tenues defectos de llene en arteria para el segmento lingular superior e inferior compatibles con trombos. Corazón de tamaño normal. Lipomatosis del septo interauricular. No se observan adenopatías hiliares o mediastínicas. Linfonodos cervicales inferiores y axilares normales. Estructura ósea sin lesiones destructivas o infiltrativas. Hernia de la línea alba.
Impresión: Tromboembolismo pulmonar como hallazgo incidental. Leve enfisema. No se observan hallazgos sugerentes de enfermedad neoplásica o enfermedad pulmonar difusa. Aterosclerosis aórtica y coronaria.